Antecedentes clínicos:
Neoplasia con primario desconocido.

Descripción de hallazgos:
Tráquea y bronquios permeables, de calibre conservado. Atelectasias basales bilaterales, mayor en el lóbulo inferior izquierdo. En ambos pulmones se observa opacidades nodulares y nódulos, algunos de contornos parcialmente definidos, otros alargados y con densidad partes blandas. A derecha la lesión de mayor tamaño se ubica en el lóbulo inferior, mide 19 mm (imagen 90) y izquierda en el lóbulo superior izquierdo, mide 22 mm (imagen 79). Quistes de aspecto enfisematoso bilaterales. No se observa derrame pleural. Aterosclerosis aórtica, de troncos supraaórticos y arterias coronarias. Tronco de la arteria pulmonar de calibre en límite normal superior. Corazón de tamaño normal. No se observan linfonodos mediastínicos son hiliares aumentados de tamaño. En la columna dorsal destacan lesiones óseas líticas superior compatibles con metástasis.

Impresión:
Atelectasias basales bilaterales. Nódulos bilaterales, que en el contexto clínico impresionan corresponder a lesiones secundarias. Metástasis óseas. Aterosclerosis aórtica y coronaria.